Tomografía computada de tórax
Descripción de hallazgos: Artefacto de movimiento lo que degrada la calidad del examen. Vía aérea principal permeable. Pulmones sin imágenes de condensación ni nódulos de aspecto sospechoso. Discretas atelectasias subsegmentarias bibasales. No se observa derrame pleural. Corazón de tamaño aumentado con predominio de las cavidades izquierdas. Ateromatosis cálcica coronaria. No se observa derrame pericárdico. Aorta y tronco arterial pulmonar principal permeables de calibre normal. Ateromatosis cálcica de la aorta. Vasos supraaórticos sin alteraciones. No se identifican adenopatías mesentéricas ni hiliares. Esqueleto torácico sin imágenes de fracturas actuales. Catéter venoso central yugular derecho con extremo distal en aurícula derecha.
Impresión: Discretas atelectasias subsegmentarias bibasales. Cardiomegalia. Ateromatosis cálcica aortocoronaria.